Tomografía computada de tórax

Descripción de hallazgos:
Árbol traqueo bronquial principal permeable. No se observan focos de condensación ni nódulos de aspecto sospechoso. Derrame pleural izquierdo laminar con pequeña atelectasia de los segmentos basales ipsilaterales. No se observa derrame pericárdico. Prótesis de aorta ascendente, en la porción tubular, que se extiende desde la raíz aórtica hasta 40mm hacia cefálico, sin evidencia de endoleaks. Colección líquida periprotésica de 67 x 55 x 48mm. Coronarias izquierda y derecha permeables. Hematoma intramural de aspecto antiguo de aorta torácica, que compromete arco aórtico y aorta descendente, incluyendo troncos supraaórticos, con algunas calcificaciones en aorta torácica descendente distal. A nivel de las arterias renales hacia distal, se convierte en disección clásica que se extiende hasta las arterias iliacas comunes, finalizando a nivel de la bifurcación en iliacas externas e internas. Disección del tercio proximal de la arteria subclavia derecha, con ambos lúmenes permeables. Pseudoaneurisma de 16mm en el tercio medio de la arteria subclavia derecha, adyacente a clips quirúrgicos. Disección del tercio proximal de la artera mesentérica superior. Arterias renales permeables, la izquierda nace del lumen verdadero y la derecha, de menor calibre, emerge del lumen falso. Válvula aórtica protésica. Tronco de la arteria pulmonar de hasta 30mm, de diámetro. Cámaras cardiacas levemente aumentadas de tamaño. No se observan linfonodos mediastínicos aumentados de tamaño. Suturas metálicas esternales continuas. Electrodos epipericárdicos metálicos. Nódulo tiroideo derecho de 6mm.

Impresión:
Evaluación de parénquima pulmonar, sin hallazgos se significado patológicos. Hematoma intramural de aspecto antiguo del arco aórtico y aorta descendente que se convierte a disección clásica a nivel de las arterias renales hacia distal. Disección aórtica Stanford A operada, con seroma periprotésico.